TC de tórax

Descripción de hallazgos:
Artefacto de movimiento. Vía aérea principal permeable. No se observan imágenes de condensación. No se observa derrame pleural ni neumotórax. Grandes vasos mediastínicos de trayecto y calibre conservados. Corazón de tamaño normal. Linfonodos mediastínicos de tamaño normal. Esqueleto torácico sin alteraciones.

Impresión diagnóstica:
Examen sin hallazgos patológicos.